Tomografía computada de tórax
Hallazgos: Árbol traqueobronquial principal permeable. Pulmones poco insuflados, con bandas de atelectasia plana en las bases. Pequeñas bullas aisladas, inespecíficas. En la adquisición en espiración hay signos de atrapamiento aéreo. Los nódulos de 4 y 5 mm del lóbulo inferior izquierdo en relación a una banda cicatricial (imagen 218, 214) del lóbulo inferior izquierdo no han variado. Moderada-severa calcificación aórtica y coronaria. Calcificación del anillo y los velos de la válvula mitral y aórtica. Reservorio subcutáneo superior izquierda con extremo distal del catéter en vena cava superior. Linfonodos mediastínicos subcentimétricos.
Impresión: Estudio sin cambios significativos respecto a control previo, no se demostró diseminación torácica. Signos de atrapamiento aéreo en espiración, que probablemente refleja patología de vía aérea de mediano calibre.